TC de tórax

Descripción de hallazgos:
Examen técnicamente adecuado, con buena opacificación de la arteria pulmonar y sus ramas. No se observa defectos de llene en el árbol arterial pulmonar compatibles con trombos. Tronco de la arteria pulmonar mide 26 mm de diámetro. Cámaras cardiacas de tamaño conservado, con relación VD/VI < 1. Moderado a severo derrame pericárdico. Anillo aórtico completo, de mayor calibre la porción derecha. Ramas supraaórticas de calibre normal, el tronco arterial braquiocefálico nace del arco derecho y las arterias carótidas común y subclavia izquierdas nacen del arco izquierdo. Este anillo determina compresión del tercio medio del esófago y de la tráquea, con leve dilatación esofágica focal a ese nivel, con mínimo contenido líquido, mide que en la aorta descendente proximal se encuentra dilatada hasta 41 mm. Aorta elongada, con placas de ateroma parcialmente calcificadas y en ramas supraaórticas. Placas de ateroma hipodensas en la arteria mesentérica superior de superficie irregular, con pequeño flap de disección de aspecto crónico. No se observa linfonodos mediastínicos aumentados de tamaño. Linfonodos hiliares derechos y subcarinales parcialmente calcificados. Leve derrame pleural bilateral, mayor a izquierda, sin signos de loculación. Árbol traqueo-bronquial principal permeable, con escasas secreciones en tráquea. Ambos lóbulos pulmonares inferiores presentan atelectasia parcial, con engrosamiento intersticial, septal y áreas parcheadas de relleno alveolar y opacidades en vidrio esmerilado. Algunos nódulos pulmonares calcificados bilaterales menores a 4 mm (imágenes 132, 152 y 185). No se observa nódulos sospechosos. Mínimo retículo subpleural periférico basal. Bula basal derecha de 20 mm. Nódulo hipodenso tiroideo izquierdo de 14 mm. Esqueleto torácico sin lesiones traumáticas ni infiltrativas evidentes. Quiste hepático de 22 mm en el segmento IVb. Lesión nodular hipervascular de 15 mm en la cabeza pancreática adyacente a la vena mesentérica superior. Lesión nodular de 8 mm en el polo superior del riñón izquierdo.

Impresión:
Sin evidencias de TEP. Doble arco aórtico, con compresión secundaria del tercio medio del esófago y la tráquea. Dilatación de aorta descendente proximal. Ateromatosis aórtica y de ramas principales, con disección de aspecto antiguo de la arteria mesentérica superior. Signos de edema pulmonar. Derrame pleural bilateral leve y derrame pericárdico moderado - severo. Lesión pancreática hipervascular, puede corresponder a un tumor neuroendocrino. Nódulo renal izquierdo, inespecífico.